TC de tórax

Antecedentes:
Tumor cervical.

Hallazgos:
Tráquea y bronquios permeables. Parénquima pulmonar de estructura normal. No se observan nódulos sospechosos ni focos de condensación. Banda atelectásica en la língula. Superficies pleurales normales, sin derrame. Aorta torácica cada con placas de ateroma en el cayado. Tronco de la arteria pulmonar de calibre normal. Corazón de tamaño normal. No se observan adenopatías hiliares o mediastínicas. Nódulos tiroideos de hasta 9 mm de diámetro. No se identifican lesiones óseas. Dilatación de la vía biliar en paciente colecistectomizada. Gran imagen redondeada con contenido líquido en el riñón derecho que comprime el parénquima renal.

Impresión:
Nódulos tiroideos. Imagen con contenido líquido renal derecha, parcialmente visible en este estudio, que impresiona corresponder a una hidronefrosis severa. Se sugiere estudio complementario.